TC de tórax

Descripción de hallazgos:
Árbol traqueo-bronquial principal permeable, bronquiectasias cilíndricas en segmento anterior del lóbulo superior derecho. Pulmones adecuadamente insuflados, sin imágenes de condensación. Tenues opacidades centrolobulillares en lóbulos superiores. Nódulo en vidrio esmerilado (imagen 96) en la língula de 8 mm. Superficies pleurales y pericardio sin alteraciones. Corazón de tamaño normal. Grandes vasos mediastínicos de trayecto y calibre normales. No se observan linfonodos mediastínicos aumentados de tamaño. Esqueleto torácico sin lesiones.

Impresión:
Nódulo pulmonar en vidrio esmerilado, se sugiere controlar. Signos de bronquiolitis respiratoria. Bronquiectasias leves.